Informe de TC de tórax

Hallazgos:
Adecuada opacificación de la arteria pulmonar y sus ramas principales, no identificando defectos de llene en el árbol arterial pulmonar sugerentes de tromboembolismo. Corazón de tamaño normal, con relación VD / VI menor de 1. Tronco de la arteria pulmonar de 29 mm. Pericardio fino, sin derrame. No se aprecia derrame pleural. Árbol traqueo-bronquial principal permeable. Secreciones en bronquio fuente derecho. Pulmones poco insuflados. Significativo aumento en densidad y algo menor incremento en extensión de las opacidades pulmonares bilaterales, que en este control corresponden principalmente a condensaciones y que afectan predominantemente el aspecto posterior de lóbulos superiores y zonas medias y ambos lóbulos inferiores. Adenopatía hiliar derecha de 12 mm, sin cambios.

Impresión:
Estudio negativo para tromboembolismo pulmonar. Aumento significativo en densidad y algo menor en extensión de las múltiples opacidades pulmonares bilaterales, predominando las condensaciones en control actual. Resto del estudio sin nuevos hallazgos.